HALLAZGOS:
Árbol traqueo-bronquial principal permeable. No se identifica focos de condensación. Nódulo de 4 mm en el segmento lateral del lóbulo medio (imagen 152). Tenue patrón de atenuación en mosaico en el lóbulo medio, inespecífico. Bandas atelectásicas bibasales. Superficies pleurales y pericardio sin alteraciones. Corazón de tamaño normal. Grandes vasos mediastínicos de trayecto y calibre normales. Ateromatosis aórtica. No se observa linfonodos mediastínicos aumentados de tamaño. Esqueleto torácico sin lesiones traumáticas ni infiltrativas evidentes.

IMPRESIÓN:
Pequeño nódulo del lóbulo medio, de naturaleza indeterminada. Ateromatosis aórtica.